Informe de TC de tórax
Hallazgos: Examen técnicamente adecuado, con buena opacificación de la arteria pulmonar y sus ramas. No se observan defectos de llene en el árbol arterial pulmonar compatibles con trombos. Tronco de la arteria pulmonar de 23 mm de diámetro. Cámaras cardiacas de tamaño conservado, con relación VD/VI < 1. Grandes vasos mediastínicos sin alteraciones. No se observan linfonodos mediastínicos aumentados de tamaño. Superficies pleurales y pericardio sin alteraciones. Árbol traqueo-bronquial principal permeable. No se identifican imágenes de condensación ni nódulos. Bandas atelectásicas bibasales. Bronquioloectasias por tracción en segmento postero medial del LID, ya presentes en estudio de 2012. Cambios degenerativos de la columna dorsal.
Impresión: Examen sin evidencias de tromboembolismo pulmonar.